TC de tórax

Hallazgos:
Tráquea y bronquios de calibre aumentado, permeables, con algunas secreciones en el lumen. Persisten bronquiectasias y cambios cicatriciales en lóbulo superior derecho y lóbulo inferior derecho. Se ha hecho evidente retículo periférico subpleural bilateral en los lóbulos inferiores, bronquiectasias y bronquiolectasias por tracción y también compromiso en vidrio esmerilado pulmonar bilateral, de distribución parcheada y predominio superior. Leve enfisema pulmonar paraseptal. No se han agregado nódulos pulmonares ni áreas de condensación. Pequeño nódulo sólido de 4 mm en el segmento lateral del lóbulo medio, sin cambios. Patrón de atenuación en mosaico pulmonar bilateral, con algunas áreas hipodensas con disminución del número estructuras vasculares. No hay evidencias de derrame pleural. Corazón de tamaño normal. Arteria pulmonar de calibre normal. Defecto de llene central en arteria lobar y segmentarias para el lóbulo medio con caracteres de tromboembolismo. Aorta de calibre y trayecto normales, con placas de ateroma calcificadas en el cayado. No se han agregado lesiones óseas. Linfonodo hiliar derecho de 9 mm sin cambios.

Impresión diagnóstica:
Examen sin evidencia de compromiso metastásico por su enfermedad base. Tromboembolismo pulmonar del lóbulo medio de aspecto agudo. No hay evidencias de sobrecarga ventricular derecha. Secuelas pulmonares derechas y signos de enfermedad de la vía aérea, estables. Aparición de de enfermedad pulmonar intersticial fibrosante. Resto del examen sin variación respecto del control previo.